Tomografía computada de tórax
Hallazgos: Árbol traqueo bronquial principal permeable. Múltiples focos bilaterales de condensación de aspecto algodonoso y vidrio esmerilado, parcheados, perilobulillares, rodeados de áreas en vidrio esmerilado, de predominio hacia los lóbulos inferiores y porciones posteriores de los lóbulos superiores. Imágenes de aspecto nodular de predominio de ambos lobulos inferiores No se observa derrame pleural. Corazón de tamaño normal. No se observa derrame pericárdico. Grandes vasos mediastínicos de calibre y trayecto conservados. Adenopatía paratraqueal superior derecha de hasta 15 mm. También impresión de existir otras adenopatías hiliares, sin lograr delimitar exactamente por la falta de uso de medio de contraste. Otros linfonodos mediastínicos comentados en número, menores a 10 mm de diámetro menor. No se observan lesiones óseas traumáticas ni destructivas evidentes. Lesión con respecto de hemangioma del cuerpo vertebral de T5. Hernia hiatal por deslizamiento.
Impresión diagnóstica: Los hallazgos descritos a nivel del parénquima pulmonar hacen plantear el diagnóstico de hemorragia alveolar. Imágenes de aspecto nodular basal bilateral Adenopatías mediastínicas y probablemente hiliares. Hernia hiatal por deslizamiento. Lesión con respecto de hemangioma del cuerpo vertebral de T5.